Tomografía computada de tórax
Hallazgos: Árbol traqueobronquial principal permeable. No se identifica focos de condensación ni nódulos sospechosos. Algunas bandas atelectásicas en lóbulos inferiores. No se observa derrame pleural ni pericárdico. Corazón de tamaño normal. Algunas calcificaciones coronarias. Grandes vasos mediastínicos de trayecto y calibre normales. Algunas placas ateromatosas aórticas. No se identifica adenopatías mediastínicas ni hiliares. No se identifica lesiones en el esqueleto torácico.
Impresión diagnóstica: Examen sin evidencias de tumor primario en el tórax. Ateromatosis aortocoronaria.